TC de tórax
Antecedentes: Neoplasia gástrica operada. Control.
Descripción de hallazgos: Tráquea y bronquios permeables. No se observan focos de condensación o nódulos sospechosos. Pequeña opacidad nodular con atenuación en vidrio esmerilado de 7 mm del lóbulo inferior derecho (imagen 230), sin cambios de morfología, densidad o tamaño al comparar con estudio anterior. Superficies pleurales normales, sin derrame. Aorta torácica y arteria pulmonar de calibre conservado. Corazón de tamaño normal. No se observan adenopatías hiliares o mediastínicas. Linfonodos cervicales inferiores y axilares normales. Estructura ósea sin lesiones destructivas o infiltrativas.
Impresión diagnóstica: Examen sin hallazgos sugerentes de diseminación de su enfermedad en el tórax. Pequeña opacidad nodular en vidrio esmerilado en el lóbulo inferior derecho, sin cambios.